TC de tórax
Hallazgos: Aorta torácica de calibre normal en todos sus segmentos. En particular, no se observa signos de coartación, aneurismas ni colaterales. Ateromatosis aórtica con presencia de placas calcificadas y otras no calcificadas con superficie irregular en la porción descendente. No se identifican flap de disección, hematoma parietal ni úlceras penetrantes. Los vasos supraaórticos de calibre y trayecto conservados. Tronco celíaco, arteria mesentérica superior y arterias renales permeables en el origen, placa de ateroma calcificada en el origen de la arteria renal izquierda, que determina estenosis menor del 50%. Tronco de la arteria pulmonar de calibre conservado, mide 22 mm, sin trombos en sus ramas principales. Corazón de tamaño normal. No se identifica derrame pericárdico. Arterias coronarias permeables, presentan algunas calcificaciones en el trayecto. Linfonodos mediastínicos de tamaño normal. Superficies pleurales y pericardio sin alteraciones. Árbol traqueobronquial principal permeable. Leve dilatación bronquial cilíndrica bibasal. No se identifica condensaciones ni nódulos pulmonares sospechosos. Atelectasias bibasales. Trazas de enfisema pulmonar centroacinar. Esqueleto torácico sin lesiones. Quistes en el riñón izquierdo de hasta 24 mm.
Impresión: Ateromatosis aórtica y coronaria. Sin evidencias de coartación aórtica.